Tomografía computada de tórax
Hallazgos: Tráquea y grandes bronquios permeables de calibre normal. Pulmones adecuadamente insuflados, presenta enfisema de carácter leve, de predominio paraseptal en los lóbulos superiores. Superficies pleurales, pericardio sin alteraciones. Mediastino libre, sin adenopatías. Aorta torácica de calibre normal con calcificación leve del arco. Pequeña calcificación coronaria. Nódulo triangular adosado de 4 mm (imagen 62) con características de linfonodo. Nódulo de 3 mm en lóbulo superior izquierdo (imagen 156).
Impresión: Pequeños nódulos pulmonares de características indeterminadas. Enfisema libre. Discreta ateromatosis cálcica aortocoronaria.